TC de tórax
Descripción de hallazgos: Examen técnicamente adecuado, con buena opacificación de la arteria pulmonar y sus ramas. Defecto de llenado central en la rama para el segmento basal anteromedial del lóbulo inferior izquierdo compatible con trombo. Tronco de la arteria pulmonar de 25 mm de diámetro. Cámaras cardiacas de tamaño conservado, con relación VD/VI < 1. Grandes vasos mediastínicos de trayecto y calibre normales. Ateromatosis aortocoronaria y de vasos supraaórticos. No se observan linfonodos mediastínicos aumentados de tamaño. Superficies pleurales y pericardio sin alteraciones. Árbol traqueo-bronquial principal permeable. Bandas atelectásicas subsegmentarias bibasales, extensas. Nódulo pulmonar sólido de 4 mm en el segmento apical del LSD (imagen 77) sin cambios respecto tomografía del año 2015 disponible. No se identifican imágenes de condensación ni otros nódulos sospechosos. Esqueleto torácico sin lesiones infiltrativas ni traumáticas evidentes. Cambios degenerativos de la columna dorsal.
Impresión: Tromboembolismo pulmonar segmentario inferior izquierdo de aspecto agudo, sin signos de sobrecarga ventricular derecha. Extensas atelectasias subsegmentarias basales. Pequeño nódulo pulmonar derecho, de comportamiento benigno. Ateromatosis aortocoronaria y de vasos supraaórticos.